Tomografía computada de tórax

Hallazgos:
Tubo endotraqueal con extremo distal a X cm de la carina. La condensación cavitada del LSD y los focos basales tienen discreto menor tamaño respecto a estudio previo. Se ha desarrollado un derrame izquierdo con componente intracisural. Leve neumotórax derecho, marginal. Tubos de drenaje y catéteres centrales sin cambios. Corazón y grandes vasos mediastínicos sin cambios. Persiste imagen de colección mediastínica a la derecha de la aorta y arteria pulmonar, sin cambios significativos, mide hasta 60 mm de diámetro mayor, sin realce parietal significativo con uso de contraste. Linfonodos paratraqueales derechos aumentados de tamaño. Esqueleto torácico sin lesiones traumáticas ni destructivas.

Impresión:
Neumonia multilobar cavitada con discreta disminución de tamaño de focos de condensación. Leve derrame pleural izquierdo, no evidente en estudio anterior. Leve neumotórax derecho marginal. Colección mediastínica sin cambios significativos.